Tomografía computada de tórax

Descripción de hallazgos:
Arbol traqueobronquial principal permeable. Enfermedad pulmonar difusa caracterizada por áreas periféricas de panalización, abundantes bronquiectasias por tracción, compromiso de todos los lóbulos pulmonares, lo que predomina en la periferia y en los lóbulos inferiores. Respecto al control previo impresiona existir una leve disminución del componente de vidrio esmerilado, y discreto aumento de las áreas de panalización. Nodulo de 6 mm. Basal lateral del LII, sin variación respecto a estudio previo. En el mediastino no observo adenopatías. Aorta de calibre normal. Corazón de tamaño global conservado. No hay derrame pleural ni pericárdico.

Impresión:
Enfermedad pulmonar difusa con signos de importante fibrosis, puede corresponder a NSIP de variedad fibrosa o a UIP.